TC de tórax

Antecedentes clínicos:
Cardiopatía coronaria. Infarto S/SDST

Hallazgos:
Parénquima pulmonar sin focos de condensación o signos de edema pulmonar. Superficies pleurales normales. Aorta torácica y arteria pulmonar de calibre conservado. Algunas placas de calcio en el cayado y aorta descendente. En la aorta ascendente no se observan placas de calcio. Algunas placas en el territorio coronario. Corazón con prominencia del VI. La pared lateral del VD a 6 mm del margen de la región media del esternón. No se identifican adenopatías hiliares o mediastínicas. Pericardio con leve cantidad líquido, en rango fisiológico. Estructura ósea sin lesiones.